Tomografía computada de tórax
Hallazgos: Tráquea y bronquios principales permeables. No se observan imágenes de condensación ni nódulos pulmonares sospechosos. Superficies pleurales y pericardio sin alteraciones. Corazón de tamaño normal. Grandes vasos mediastínicos de calibre y trayecto conservados. Ateromatosis calcificada aórtica y vasos supraaórticos. No se identifican linfonodos mediastínicos aumentados de tamaño. No se observan lesiones óseas infiltrativas ni destructivas. Calcificaciones mamarias izquierdas. Clips quirúrgicos en lecho vesicular. Dilatación de la vía biliar, sin factor obstructivo evidente. Aneurisma de arteria renal derecha con calcificaciones periféricas, sin cambios.
Impresión diagnóstica: Control de cáncer de mama izquierda sin signos de diseminación torácica.